INFORME DE TC DE TÓRAX

DESCRIPCIÓN DE HALLAZGOS:
Tráquea y bronquios principales permeables. Compromiso pulmonar difuso caracterizado por opacidades en vidrio esmerilado, retículo intralobulillar y pequeñas áreas de condensación que se distribuyen en focos parchados en ambos campos con predominio en el lóbulo inferior derecho, no hay derrame pleural. No hay lesiones cavitadas. En el mediastino no hay adenopatías. Corazón de tamaño normal. No hay derrame pericárdico. Esófago torácico de características normales. Numerosas lesiones óseas vertebrales y costales, destacando en el arco anterior de la quinta costilla una lesión con importante componente de partes blandas. Vía venosa yugular derecha con extremo distal en vena cava superior.

IMPRESIÓN DIAGNÓSTICA:
El compromiso pulmonar descrito sugiere como primera posibilidad una neumonía ¿germen oportunista?. Lesiones óseas vertebrales y costales en el contexto de su patología de base.